Hallazgos: Árbol tráqueo-bronquial principal permeable. Grandes vasos mediastinicos de trayecto normal. Tronco de la arteria pulmonar dilatado, mide 35 mm. Placas de ateroma calcificadas aórticas. Pulmones poco insuflados, no se observan focos de condensación. Opacidades en banda y algunas lineales bilaterales de aspecto atelectásico, la mayor de ellas en la língula. Fenómenos de hipoventilación en base derecha. No se observa derrame pleural. No se observa linfonodos mediastínicos aumentados de tamaño. Corazón con prominencia del ventrículo izquierdo. Fracturas costales bilaterales de aspecto antiguo, mayor a derecha.
Impresión: Examen sin evidencia de foco infeccioso pulmonar. Aumento de calibre del tronco de la arteria pulmonar sospechoso de hipertensión.